Informe de TC de tórax

Hallazgos:
Examen técnicamente adecuado, con opacificación de la arteria pulmonar y sus ramas. No se observan defectos de llene en el árbol arterial pulmonar compatibles con trombos. El tronco de la arteria pulmonar mide 38 mm, de mayor cuantía en comparación estudio previo. Cámaras cardíacas de tamaño conservado, con relación VD/ VI menor a 1. No se observan trombos intracavitarios. Engrosamiento pericárdico difuso asociado a derrame hiperdenso, con un espesor de hasta 12 mm, similar respecto estudio previo. Moderado derrame pleural derecho y leve izquierdo, que no ha variado significativamente. Atelectasias de los lóbulos inferiores similar a estudio previo, mayor a derecha, donde se observa compromiso los segmentario basal medial, basal posterior y subsegmentario de los restantes. Persiste el extenso patrón nodular y micronodular aleatorio asociado a leve engrosamiento septal. No se han agregado focos de condensación. También permanecen las grandes adenopatías cervicales inferiores y mediastínicas, con centro hipodenso de aspecto necrótico, asociadas a aumento de atenuación del tejido adiposo circundante. No se han agregado colecciones. Catéter central izquierdo con extremo distal en la unión cavo atrial. Fractura no desplazada del cuarto arco costal derecho, sin cambios.

Impresión:
Examen sin evidencia de tromboembolismo pulmonar. Extenso compromiso pulmonar micronodular y adenopatías mediastínicas, compatibles con TBC, sin variación significativa. Signos de pericarditis. Similar derrame pleural bilateral. Dilatación de la arteria pulmonar, de leve mayor cuantía. Fractura del cuarto arco costal derecho, sin cambios. Resto del estudio sin nuevos hallazgos.